Descripción de hallazgos: Árbol traqueo-bronquial principal permeable. No se observa focos de condensación ni nódulos sospechosos. Superficies pleurales y pericardio sin alteraciones. Corazón de tamaño normal. Calcificaciones coronarias. Grandes vasos mediastínicos de trayecto y calibre normales. Ateromatosis de predominio no calcificada parietal aórtica, con placas de superficie irregular en el arco. No se observan linfonodos mediastínicos aumentados de tamaño. Esqueleto torácico sin lesiones de aspecto agresivo. Nódulos tiroideos bilaterales.
Impresión: Ateromatosis aortocoronaria. Nódulos tiroideos.